TC de tórax
Hallazgos: Árbol traqueo-bronquial principal permeable, con presencia de algunas secreciones mucosas en bronquios lobares inferiores e impactaciones mucosas de la vía aérea periférica. Engrosamiento difuso de las paredes bronquiales. No se observa focos de condensación ni nódulos sospechosos. Persisten, aunque han disminuido en extensión, las opacidades pequeñas nodulares centrolobulillares en vidrio esmerilado mal definidas de los segmentos basales medial del LID y en el LM, pero han aumentado el segmento basal anterior del lóbulo inferior derecho y han aparecido otras en los segmentos basales lateral y anteromedial del lóbulo inferior izquierdo. Patrón de atenuación en mosaico pulmonar bilateral, con atrapamiento aéreo en la adquisición en espiración. Superficies pleurales y pericardio sin alteraciones. Corazón de tamaño normal. Grandes vasos mediastínicos de trayecto y calibre normales. No se observa linfonodos mediastínicos aumentados de tamaño. Esqueleto torácico sin lesiones.
Impresión: Signos de inflamación de la vía aérea pequeña del lóbulo medio y lóbulos inferiores, mayor que en estudio previo y elementos de bronquiolitis constrictiva.